Hallazgos: Marcapaso bicameral definitivo ubicado en la pared torácica superior izquierda, sus electrodos se ven sobre proyectados a la aurícula y ventrículo derecho. Árbol tráqueo-bronquial principal permeable. Grandes vasos mediastínicos de trayecto y calibre normal. Ateromatosis cálcica de aorta torácica, vasos supraaórticos y arterias coronarias. Pulmones bien insuflados, sin imágenes de condensación. Leve enfisema paraseptal y centrolobulillar, de predominio lóbulos superiores. Nódulos calcificados en los segmentos ápicoposterior del LSI, apical del LSD y lateral del LID, de hasta 4 mm. . No se observa derrame pleural. No se observa linfonodos mediastínicos aumentados de tamaño. Corazón de tamaño normal. Lesión esclerótica en el arco posterior de la sétima costilla derecha. Cambios degenerativos toracolumbares. No se identifican lesiones traumáticas en el esqueleto torácico. Lesiones hipodensas renales bilaterales, de hasta 30 mm.
Impresión diagnóstica: Leve enfisema paraseptal y centrolobulillar. Nódulos pulmonares calcificados, benignos. Ateromatosis cálcica de aorta torácica, vasos supraaórticos y arterias coronarias. Lesión esclerótica en el arco posterior de la sétima costilla derecha. Cambios degenerativos toracolumbares Lesiones hipodensas renales bilaterales, de hasta 30 mm, probablemente quísticas.